HALLAZGOS:
Tráquea y bronquios principales permeables. Engrosamiento bronquial difuso. No se observa imágenes de condensación. Nódulo pulmonar derecho poligonal adosado a la cisura mayor de 7 mm, compatible con linfonodo intrapulmonar. Opacidades reticulares bilaterales de distribución predominante subpleural y con un leve gradiente ápico basal asociado a la presencia de bronquiectasias y bronquiolectasias por tracción y vidrio esmerilado de similar distribución asociados a leve panalización basal. Mínimo enfisema paraseptal. Pericardio sin alteraciones. No se observa derrame pleural. Grandes vasos mediastínicos de calibre y trayecto conservados. Placas calcificadas en arco y porción descendente de la aorta torácica y de vasos supraaórticos. No se observa linfonodos mediastínicos aumentados de tamaño. En cortes del abdomen se observa una lesión renal derecha, que posiblemente corresponda a un quiste.

IMPRESIÓN:
Leve enfisema y signos de enfermedad pulmonar intersticial fibrótica, con patrón de neumonía intersticial usual (UIP). Ateromatosis aórtica y de vasos supraaórticos.